INFORME DE TC DE TÓRAX

HALLAZGOS:
Árbol traqueo-bronquial principal permeable. Leve engrosamiento bronquial difuso. No se observa imágenes de condensación. Pequeña opacidad atelectásica lingular inferior. Nódulo sólido de 3 mm (imagen 157) en segmento superior de LID, sin cambios. No han aparecido nuevos nódulos pulmonares. Superficies pleurales y pericardio sin alteraciones. Corazón de tamaño normal. Tenues calcificaciones parietales en vasos coronarios izquierdos, que no ha variado significativamente. Grandes vasos mediastínicos de trayecto y calibre normales. Finas placas ateromatosas hipodensas en aorta torácica descendente. No se observan linfonodos mediastínicos ni axilares aumentados de tamaño. Esqueleto torácico sin lesiones agresivas evidentes.

IMPRESIÓN:
Pequeño nódulo sólido en LID, inespecífico, sin cambios. Ateromatosis aórtica y de vasos coronarios. Resto estudio sin nuevos hallazgos.